Tomografía computada de tórax

Hallazgos:
Árbol tráqueo-bronquial principal permeable. Pulmones sin imágenes de condensación. Los nódulos pulmonares bilaterales, algunos con distribución perilinfática, no muestran cambios significativos. El nódulo sólido del segmento superior del lóbulo inferior derecho no presenta cambios en su tamaño ni en su morfología. Las áreas de confluencia nodular previamente descritas en los lóbulos superiores no presentan variaciones. Enfisema paraseptal y centrolobulillar bilateral sin cambios. No se observa derrame pleural. Linfonodos mediastínicos e hiliares aumentados de tamaño, algunos calcificados, sin cambios. Corazón de tamaño normal. Grandes vasos mediastínicos de trayecto y calibre normales. Fracturas costales derechas de aspecto antiguo. Pequeña hernia diafragmática posterior derecha con contenido adiposo.

Impresión diagnóstica:
Hallazgos compatibles con neumoconiosis. Nódulos pulmonares y adenopatías mediastínicas e hiliares sin cambios significativos. Enfisema pulmonar.